Tomografía computada de tórax

Hallazgos:
Examen técnicamente adecuado con opacificación óptima de la arteria pulmonar. No se observan defectos luminales sugerentes de trombosis. El tronco de la arteria pulmonar mide 26 mm. La aorta ascendente mide 33 mm. Leve aumento de tamaño de aurícula izquierda. Pericardio fino. Stent ubicado a nivel del extremo proximal de la descendente anterior. No se observan linfonodos mediastínicos aumentados de tamaño. Árbol traqueo bronquial principal permeable. Destaca engrosamiento del intersticio axial, asociado a septos prominentes bilaterales. No se observa el nódulo en vidrio esmerilado descrito previamente. Atelectasias pasivas subsegmentarias de lóbulos inferiores, secundario a un leve derrame pleural bilateral. No se observa lesiones óseas destructivas. Pequeña burbuja aérea adyacente al borde anterior del lóbulo hepático izquierdo, en el contexto post quirúrgico. Nefrolitiasis izquierda de 3 mm, no obstructiva. Pequeña hernia hiatal por deslizamiento.

Impresión diagnóstica:
Examen sin evidencias de tromboembolismo pulmonar. Signos de congestión pulmonar. Atelectasias pasivas bibasales y leve derrame pleural bilateral. Nefrolitiasis izquierda no obstructiva.